DESCRIPCIÓN DE HALLAZGOS: Árbol traqueo bronquial principal permeable. No se observa focos de condensación ni nódulos mayores de 3 mm. Enfisema paraseptal y centrolobulillar leve, con algunas bulas aisladas de hasta 13 mm. Corazón de tamaño normal. Extensas calcificaciones coronarias. Pericardio fino, sin derrame. Derrame pleural bilateral leve a derecha y leve a moderado a izquierda, con atelectasia de segmentos posteriores de los lóbulos inferiores. Grandes vasos mediastínicos de calibre normal. Tronco de la arteria pulmonar mide 25mm. Placas mixtas en arco aórtico y aorta descendente. Calcificaciones en algunos vasos supraaórticos. Linfonodos mediastínicos menores de 10 mm. Esqueleto torácico sin lesiones infiltrativas evidentes. Secuela de fractura no consolidada del 8º arco costal posterior izquierdo, con pseudoartrosis. Nódulos tiroideos bilaterales, el mayor a izquierda de 8 mm. Catéter yugular derecho con extremo distal en aurícula derecha. Catéter venoso epicutáneo izquierdo, con extremo distal insinuado en cayado de la ácigos. Sonda enteral con extremo distal intragástrico.
IMPRESIÓN: Derrame pleural bilateral mayor a izquierda, donde es de leve a moderada cuantía. Enfisema pulmonar leve. Ateromatosis aórtica, coronaria y de troncos supraaórticos. Nódulos tiroideos.